Hallazgos:
Examen técnicamente adecuado, con buena opacificación de la arteria pulmonar y sus ramas. No se observan defectos de llene en el árbol arterial pulmonar compatibles con trombos. Tronco de la arteria pulmonar de 28 mm de diámetro. Cámaras cardiacas de tamaño conservado, con relación VD/VI < 1. Grandes vasos mediastínicos sin alteraciones. No se observan linfonodos mediastínicos aumentados de tamaño. Superficies pleurales y pericardio sin alteraciones. Árbol traqueo-bronquial principal permeable. Pulmones adecuadamente insuflados. Foco de condensación-atelectasia en el segmento basal posterior de ambos lóbulos inferiores. Bandas atelectásicas subsegmentarias en la língula, en el segmento superior del lóbulo inferior izquierdo y en el lóbulo medio. Cambios degenerativos de la columna dorsal. Clips quirúrgicos en lecho vesicular. Aerobilia, probablemente en contexto postquirúrgico reciente.

Impresión:
Examen sin evidencias de tromboembolismo pulmonar. Focos de condensación bilaterales, probablemente de etiología inflamatoria-infecciosa. Atelectasias subsegmentarias bialterales.